Tomografía computada de tórax
Descripción de hallazgos: Nódulo pulmonar del lóbulo inferior derecho de 7 mm, sin cambios. También se observan dos pequeños nódulos en el lóbulo medio de 2 y 3 mm, también sin variaciones al comparar con estudios anteriores. Grandes vasos de configuración y calibre conservado. No se observan linfonodos hiliares o mediastínicos aumentados de tamaño. Ateromatosis aórtica. Corazón de tamaño normal
Impresión: Control nódulos pulmonares, sin cambios al comparar con estudios previos.